Hallazgos:
Tráquea y bronquios principales permeables. Leve dilatación bronquial cilíndrica bibasal. Algunas impactaciones mucosas en la vía aérea distal. Nódulo sólido de 2 mm localizado en el segmento posterior de lóbulo superior derecho (Imagen 86). No se observa nódulos de morfología sospechosa. Nódulo sólido calcificado de 2 mm benigno en el segmento medial del lóbulo medio (Imagen 136). No se identifican imágenes sugerentes de foco de condensación ni derrame pleural. Bandas atelectásicas bibasales. Pericardio fino. Corazón de tamaño normal. Calcificación valvular aórtica. Dilatación de la aorta ascendente de hasta 42 mm de diámetro. Tronco arterial pulmonar de calibre conservado. Ateromatosis aórtica y coronaria parcialmente calcificada. No se identifican linfonodos mediastínicos mayores a 10 mm. Pequeña hernia hiatal por deslizamiento. No se observa lesiones óseas traumáticas ni destructivas.

Impresión diagnóstica:
Dilatación de la aorta ascendente. Ateromatosis de la aorta. Hernia hiatal.